Tomografía computada de tórax
Hallazgos: Árbol traqueo-bronquial principal permeable, con algunas secreciones traqueales bajas. No se observan imágenes de condensación ni nódulos. Atelectasia de segmentos basales anteromedial y lateral izquierdos, sin cambios, con ascenso del hemidiafragma izquierdo. Quiste aéreo en el lóbulo superior derecho, inespecífico, sin cambios. Mínimo derrame pleural izquierdo. No se observa derrame pericárdico. Corazón de tamaño normal. Grandes vasos mediastínicos de trayecto y calibre normales. Colaterales venosas en la pared torácica. Adenopatía paracardiaca derecha de 12 mm de eje menor, de menor tamaño que en estudio previo, en que medía 14 mm. No observo otros linfonodos aumentados de tamaño. No se observa lesiones óseas infiltrativas. Signos de daño hepático crónico con elementos de hipertensión portal. Colelitiasis. Ginecomastia bilateral.
Impresión: Mínimo derrame pleural izquierdo. Adenopatía paracardiaca derecha, de menor tamaño.